TC de tórax

Hallazgos:
Examen técnicamente adecuado, con buena opacificación de la arteria pulmonar y sus ramas. No se observan defectos de llene en el árbol arterial pulmonar compatibles con trombos. Tronco de la arteria pulmonar de 28mm de diámetro. Cámaras cardiacas de tamaño conservado, con relación VD/VI < 1. Grandes vasos mediastínicos de calibre conservado. Múltiples placas ateromatosas calcificadas aórticas. No se observan linfonodos mediastínicos aumentados de tamaño. Superficies pleurales y pericardio sin alteraciones. Árbol traqueo-bronquial principal permeable. Pulmones adecuadamente insuflados, con densidad irregular de aspecto cicatricial en segmento lateral del lóbulo medio, atelectasia subsegmentaria basal izquierda, imagen quística de 15mm en segmento basal anteromedial izquierdo, y escasas opacidades reticulares basales periféricas izquierdas. Nódulo sólido de 5mm en segmento basal lateral derecho Esqueleto torácico sin lesiones de aspecto agresivo. En porciones visibles de abdomen se observa la vesícula biliar distendida, con un engrosamiento parietal irregular del fondo, asociado a una masa polipoidea intraluminal de aproximadamente 35 x 29mm, con algunos pequeños vasos que realzan en fase arterial en su espesor.

Impresión:
Ateromatosis aórtica. Nódulo pulmonar sólido basal lateral derecho de naturaleza indeterminada. Masa parietal vesicular de aspecto neoplásico